Informe de TC de tórax
Descripción de hallazgos: Árbol tráqueo-bronquial principal permeable. No se observa focos de condensación. Atelectasias subsegmentarias en lóbulo medio y língula. Nódulos pulmonares bilaterales, algunos de ellos subpleurales, de hasta 4 mm, que no han variado respecto a TC previa. No se observa derrame pleural. Grandes vasos mediastínicos de trayecto y calibre normales, con algunas placas de ateroma parietales aórticas. Aumento de tamaño del ventrículo derecho. Leve aumento de tamaño de las adenopatías prevasculares, actualmente miden hasta 13 mm (previamente medían hasta 11mm) y de las retrocrurales, que actualmente miden 10 mm (previo 8 mm) Las restantes adenopatías cervicales inferiores, supraclaviculares, paratraqueales, periesofágicas, subcarinales y paraaórticas no muestran variaciones significativas. Reservorio de quimioterapia en pared torácica anterior izquierda con catéter con extremo en tronco venoso braquiocefálico izquierdo, con leve cantidad de líquido y burbujas de gas en el mediastino anterior adyacente a dicho extremo.
Impresión: Leve aumento de tamaño de adenopatías prevasculares y retrocrurales. Pequeños nódulos pulmonares bilaterales, de naturaleza indeterminada, sin cambios. Leve dilatación del ventrículo derecho. Cambios de aspecto inflamatorio perivasculares en relación a extremo de catéter venoso braquiocefálico izquierdo.